Informe de TC de tórax

ANTECEDENTES CLINICOS: Ca Tiroides op 2007. Control nodulos pulmonares Pequeños nódulos pulmonares calcificados de aspecto residual . Los nódulos pulmonaresno calcificados menores de 5 mm de diámetro, ubicados en el segmento superior del lóbulo inferior izquierdo, segmento apico posterior del lóbulo superior izquierdo y lóbulo medio no presentan cambios de tamaño. Ha disminuido el tejido timico remanente en mediastino anterior. Grandes vasos mediastínicos sin alteraciones. Corazón de tamaño normal. No observo derrame pleural.

Impresión diagnóstica:
Pequeños nódulos pulmonares de naturaleza indeterminada sin cambios con respecto a examen previo.